HALLAZGOS:
Árbol traqueobronquial principal permeable. Pulmones adecuadamente insuflados, sin imágenes de condensación ni nódulos. Superficies pleurales y pericárdicas sin alteraciones. Grandes vasos mediastínicos sin alteraciones. Calcificaciones parietales aórticas. Linfonodos mediastínicos de tamaño normal. Corazón de tamaño normal. Esqueleto torácico sin alteraciones.

IMPRESIÓN:
Calcificaciones parietales aórticas.